HALLAZGOS:
Árbol traqueo-bronquial principal permeable. No se observan imágenes de condensación. Opacidad en vidrio esmerilado y finas bandas densas en el segmento posterior del LID, sin cambios significativos. Persiste nódulo pulmonar de 4 mm en lóbulo inferior izquierdo (imagen 90), sin cambios. No se observan nuevas imágenes nodulares sospechosas. Superficies pleurales sin alteraciones. Corazón de tamaño normal. Persiste leve derrame pericárdico, de menor cuantía que en examen previo. Catéter con reservorio en pared torácica derecha, con extremo distal en vena cava superior. Grandes vasos mediastínicos son de calibre y trayecto conservado. No se observan linfonodos mediastínicos aumentados de tamaño. Cambios degenerativos multisegmentarios en columna dorsal.

IMPRESIÓN DIAGNÓSTICA:
Nódulo pulmonar en lóbulo inferior izquierdo, sin cambios respecto a estudio previo.